TC de tórax
Descripción de hallazgos: Árbol tráqueo-bronquial principal permeable. Leve dilatación bronquial bilateral de predominio basal. Resolución de las áreas de condensación y disminución de los focos de vidrio esmerilado descritos en estudio previo. Persiste vidrio esmerilado periférico bilateral, de predominio posterior y basal, con bronquiolectasias aisladas y algunas bandas parenquimatosas. No se observa panal. Trazas de enfisema centrilobulillar. Superficies pleurales sin alteraciones. No se observa derrame pleural. Grandes vasos mediastínicos de trayecto y calibre normal. Placas calcificadas en el arco aórtico y aorta descendente. Corazón de tamaño normal. Leve cantidad líquido pericárdico. No se observa linfonodos mediastínicos aumentados de tamaño. No se observa lesiones óseas traumáticas ni destructivas. Hemangiomas de los cuerpos vertebrales de T8 y T10. Cambios degenerativos de la columna dorsal. Bocio nodular, sin cambios.
Impresión: Enfermedad intersticial difusa con mínima fibrosis, con patrón indeterminado, estable. Resolución de las áreas de condensación y disminución de los focos de vidrio esmerilado. Ateromatosis aórtica. Bocio nodular.